TC de tórax

Descripción de hallazgos:
Aumento de tamaño de ambos lóbulos tiroideos. Árbol tráqueo-bronquial principal permeable. Grandes vasos mediastínicos de trayecto y calibre normal. Bandas atelectasicas en segmentos posteriores de ambas bases pulmonares. No se observan áreas de condensación Se observan dos nódulos de 2 mm uno en el segmento apical del LSD y otro calcificado en el segmento inferior de la língula. No se observa derrame pleural. Pequeño defecto diafragmático posterior izquierdo con herniación de tejido adiposo de 4,3 x 3 cm sin signos de complicación No se observa linfonodos mediastínicos aumentados de tamaño. Corazón de tamaño normal.

Impresión:
- Dos nódulos pulmonares calcificados de aspecto benigno - Pequeña hernia diafragmática (tipo Bochdalek) sin signos de complicación. - Aumento de tamaño de Tiroides que se sugiere estudiar en forma dirigida.